Hallazgos: Árbol traqueo-bronquial principal permeable. Pulmones adecuadamente insuflados No se observa imágenes de condensación. Múltiples nódulos pulmonares bilaterales de hasta 5 mm (LSI imagen 53), sin cambios respecto a examen anterior. No han aparecido otros nódulos. Superficies pleurales y pericardio sin alteraciones. Corazón de tamaño normal. Calcificaciones coronarias y aortica descendente parietal. Grandes vasos mediastínicos de trayecto y calibre normales. No se observan linfonodos mediastínicos aumentados de tamaño. Esqueleto torácico sin lesiones traumáticas ni infiltrativas evidentes.
Impresión diagnóstica: Múltiples nódulos pulmonares bilaterales, sin cambios respecto a examen previo.